Tomografía computada de tórax
Descripción de hallazgos: Examen técnicamente adecuado, con buena opacificación de la arteria pulmonar y sus ramas. No se observan defectos de llene en el árbol arterial pulmonar compatibles con trombos. Tronco de la arteria pulmonar de 23 mm de diámetro. Cámaras cardiacas de tamaño conservado, con relación VD/VI < 1. Grandes vasos mediastínicos de calibre normal. Múltiples adenopatías mediastínicas, algunas de ellas confluentes, midiendo hasta 20mm a nivel subcarinal. Superficies pleurales y pericardio sin alteraciones. Árbol traqueo-bronquial principal permeable. Impresiona haber aumentado el compromiso fibrótico difuso en comparación con estudios previos, con mayor extensión de las áreas de patrón reticular y panalización . Han aparecido múltiples focos parcheados bilaterales, de densidad en vidrio esmerilado, que predominan hacia las regiones perihiliares del lóbulo superior derecho. Leve enfisema paraseptal apical bilateral. Esqueleto torácico sin lesiones de aspecto agresivo.
Impresión: Examen sin evidencias de tromboembolismo pulmonar. Enfermedad pulmonar intersticial con signos de fibrosis de leve mayor magnitud, asociado a múltiples focos de densidad en vidrio esmerilado, de aspecto inflamatorio-infeccioso. Leve enfisema paraseptal bilateral sin cambios respecto a examen previo.